Tomografía computada de tórax

Hallazgos:
Examen técnicamente limitado por movimiento e hipoinsuflación. Arbol traqueobronquial principal permeable y de calibre conservado. Grandes vasos de calibre y trayecto normales. Escasas placas ateromatosas calcificadas en aorta descendente. Bandas atelectásicas subsegmentarias en ambas bases mayor a derecha. Derrame pleural laminar izquierdo. No se observa neumotórax. Corazón de tamaño normal, sin derrame pericárdico.

Impresión:
Bandas atelectásicas subsegmentarias bibasales. Ateromatosis cálcica aórtica. Derrame laminar izquierdo.